TC de tórax

Hallazgos:
Examen técnicamente adecuado, con buena opacificación de la arteria pulmonar y sus ramas. Se observa un defecto de llene en la rama de la arteria para el segmento apical del lóbulo superior derecho, compatible con trombo. Tronco de la arteria pulmonar de 24 mm de diámetro. Cámaras cardiacas de tamaño conservado, con relación VD/VI < 1. Hipertrofia miocárdica del ventrículo izquierdo. Ateromatosis cálcica del arco aórtico y vasos supraaórticos. No se observan linfonodos mediastínicos aumentados de tamaño. Superficies pleurales y pericardio sin alteraciones. Árbol traqueo-bronquial principal permeable. Tubo traqueal bien posicionado. Pulmones sin imágenes de condensación ni nódulos. De las opacidades, seguidas del lado en el lóbulo inferior derecho. Sonda enteral avanzada a estómago. Esqueleto torácico sin lesiones traumáticas ni infiltrativas evidentes.

Impresión:
Examen compatible con trombo en la arteria para segmento apical del lóbulo superior derecho. Hipertrofia miocárdica del ventrículo izquierdo. Ateromatosis aórtica y vasos supraaórticos.